Tomografía computada de tórax

Hallazgos:
Vía aérea principal permeable. Foco de condensación que compromete los segmentos basales del lóbulo inferior izquierdo. Opacidades parenquimatosas en vidrio esmerilado de distribución en parche bilaterales, de predominio peribroncovascular, asociadas a pequeños focos nodulares de relleno alveolar, especialmente en el lóbulo inferior derecho. Leve derrame pleural bilateral. No se observa neumotórax. Grandes vasos mediastínicos de calibre normal. Corazón de tamaño normal. Linfonodos mediastínicos de tamaño normal.

Impresión:
Foco de condensación del lóbulo inferior izquierdo. Opacidades de relleno alveolar y en vidrio esmerilado pulmonares bilaterales según lo descrito, posiblemente de naturaleza inflamatoria- infecciosa. Leve derrame pleural bilateral.